Hallazgos:
Aorta torácica de calibre normal en todos sus segmentos. Presenta múltiples placas ateromatosas en toda su extensión, algunas calcificadas y otras hipodensas. No se identifica flap de disección, hematomas ni estenosis significativa. Troncos supraaórticos de configuración habitual, con múltiples placas ateromatosas, sin determinar estenosis significativa. No se observan focos de sangrado activo en este estudio. Tronco de la arteria pulmonar de 24 mm de diámetro. Corazón de tamaño normal. Calcificaciones en arterias coronarias y en los velos de la válvula aórtica. Pericardio sin alteraciones. No se observa linfonodos mediastínicos mayores de 10 mm. Vía aérea central permeable, con tubo traqueal con extremo distal a 33 mm de la carina. Calcificaciones parietales bronquiales. Opacidades en vidrio esmerilado bilaterales, parcheadas, de predominio en el lóbulo inferior derecho, con engrosamiento de septos interlobulillares. Atelectasia del lóbulo inferior izquierdo. Derrame pleural moderado - severo a izquierda. Se identifican fracturas en la segunda, tercera, cuarta, quinta y sexta costillas derechas, comprometiendo en estas últimas dos, los arcos anteriores y posteriores.

Impresión diagnóstica:
Opacidades en vidrio esmerilado bilaterales, parcheadas, con engrosamiento de septos interlobulillares, sugerente de edema, menos probable etiología inflamatoria infecciosa. Atelectasia lobar inferior izquierda. Derrame pleural moderado - severo izquierdo. Fracturas costales derechas múltiples. Extensa ateromatosis aórtica y vasos supraaórticos.